Hallazgos: Examen limitado por artefacto de movimiento e hipoinsuflación pulmonar. Árbol traqueo-bronquial principal permeable. Múltiples focos de condensación bilaterales, en los segmentos posterior de lóbulo superior derecho, lingular y predominantemnte en ambos lóbulos inferiores, con signos de organización. También se observan tenues opacidades en vidrio esmerilado circundantes a los focos de condensación. Leve derrame pleural derecho. No se observa derrame pleural izquierdo. Corazón aumentado de tamaño, a expensas de cámaras cardíacas izquierdas. Placas de ateroma calcificadas en arterias coronarias. Superficie pericárdica sin alteraciones. Grandes vasos mediastínicos de calibre normal. Múltiples placas calcificadas aórticas y en los vasos supraaórticos. No se observan linfonodos mediastínicos ni axilares aumentados de tamaño. En esqueleto torácico no se observan lesiones óseas destructivas. Cambio degenerativos dorsales. Hernia hiatal. Vía biliar dilatada, el colédoco mide hasta 9 mm, sin un factor obstructivo evidente
Impresión: Neumonía multifocal con focos de condensación según lo descrito. Hallazgos imagenológicos de apariencia atípica para neumonía COVID 19. Considerar otras etiologías en el diagnóstico diferencial. Leve derrame pleural derecho. Cardiomegalia. Ateromatosis aórtica en vasos supraaórticos y coronarias. Vía biliar dilatada, sin factor obstructivo evidente. Hernia hiatal.